TC de tórax
Descripción de hallazgos: Árbol traqueo-bronquial principal permeable. No se observa focos de condensación. Nódulo en el segmento apical del LSD (imagen 37) sin cambios. No han aparecido nuevos nódulos. No se observa derrame pleural ni neumotórax. Superficies pleurales y pericardio sin alteraciones. Corazón de tamaño normal. Vena subclavia izquierda de menor calibre en comparación con su homónimo contralateral, con colaterales en la pared torácica superior. El resto de los vasos mediastínicos de trayecto y calibre conservados. Las adenopatías mediastínicas han disminuido de tamaño. P.ej. La adenopatía subcarinal que medía 24 mm, mide 18 mm en este control. Las adenopatías mediastínicas superiores presentan leve menor tamaño p.ej. aquella ubicada entre la carótida y la subclavia izquierda de 18 mm actualmente mide 16 mm. Adenopatía en relación a los vasos subclavios que medía 13 mm mide 11 mm en este control. También ha disminuido levemente tamaño una adenopatía retrocrural. Catéter de reservorio pectoral izquierdo con extremo distal en vena cava superior. Secuelas de fracturas costales izquierdas, sin cambios. No se identifica lesiones óseas destructivas en el esqueleto torácico.
Impresión: Adenopatías mediastínicas de menor tamaño que en estudio previo. Leve disminución de tamaño de adenopatía en relación a la cadena subclavia izquierda. Pequeño nódulo pulmonar derecho, sin cambios. Secuelas de trombosis venosa subclavia izquierda.